TOMOGRAFÍA COMPUTADA DE TÓRAX

HALLAZGOS:
Mastectomía izquierda. Opacidades lineales en vértice de pulmon izquierdo, asociado a disminución de volumen y bronquiectasias de tracción compatible con secuelas de neumonitis actínica. Pequeños nódulos pulmonares calcificados. Árbol tráqueo-bronquial principal permeable. Grandes vasos mediastínicos de trayecto y calibre normal. Calcificaciones parietales en cayado aortico. No se observa linfonodos mediastínicos aumentados de tamaño. Corazón de tamaño normal.

IMPRESIÓN:
Atelectasias cicatriciales y bronquiectasias de tracción en vértice del lobulo superior izquierdo, compatible con secuelas de neumonitis actínica.